Tomografía computada de tórax

Hallazgos:
Válvula aórtica tricúspide de velos engrosados, severamente calcificados (score de calcio de 1800 UA) con apertura sistólica limitada. No hay calcificación de la aorta ascendente. Aorta torácica permeable. No se observa flap de disección ni hematoma intramural. Placas de ateroma cálcicas y no cálcicas aórticas, con placa de superficie irregular en la aorta abdominal proximal al origen del tronco celíaco. Medidas aórticas: Segmento Medida (mm) Anillo valvular aórtico 19 x 21 Porción sinusal 27 x 29 x 30 Unión sino-tubular 27 x 30 Aorta ascendente proximal 33 x 33 Aorta ascendente distal 31 x 31 Arco aórtico transverso 29 x 30 Arco aórtico distal 27 x 27 Istmo 27 x 30 Aorta descendente 25 x 26 Aorta infradiafragmática 22 x 23 Aorta a la altura del tronco celíaco 20 x 21 Aorta a la altura de la arteria mesentérica superior 20 x 19 Aorta a la altura de las arterias renales 17 x 18 Aorta infrarrenal 16 x 16 La arteria CD tiene origen alto desde la aorta ascendente tubular como variante anatómica. Arterias supraaórticas permeables, de configuración habitual. Ateromatosis cálcica de la subclavia izquierda. Vena yugular izquierda de menor calibre, permeable, puede corresponder a trombosis crónica recanalizada. El tronco de la arteria pulmonar es de calibre normal. Corazón de tamaño normal. No se observa derrame pericárdico. Ateromatosis cálcica de arterias coronarias. No se observa linfonodos mediastínicos aumentados de tamaño. No se observa derrame pleural ni engrosamientos pleurales. Árbol traqueo-bronquial principal permeable. No se observan focos de condensación ni nódulos pulmonares que midan más de 5 mm. Algunos granulomas pulmonares calcificados, benignos. Tiroides aumentada de tamaño, con nódulos hipodensos. No se observa lesiones óseas de aspecto agresivo. Cambios degenerativos dorsolumbares, con osteofitos anteriores formando puentes óseos. Hernia hiatal por deslizamiento. Leve engrosamiento simétrico del tercio superior esofágico, de aspecto edematoso. Algunos linfonodos periesofágicos de hasta 5 mm. Quiste hepático de 15 mm en el segmento I y de 8 mm en el segmento V. Lesiones hipodensas bilaterales, de aspecto quístico. Pequeño lipoma de 11 mm en el músculo dorsal ancho derecho.

Impresión diagnóstica:
Esclerosis cálcica avanzada de la válvula aórtica. Raíz aórtica y aorta ascendente de calibre en límites normales. Ateromatosis aortocoronaria. Bocio nodular.